Hallazgos:
Vía aérea principal permeable. No se observa focos de condensación. Atelectasia basal derecha. Opacidad nodular de 11 mm en el segmento superior del lóbulo inferior izquierdo (imagen 126) de mayor tamaño en examen previo (medía 7 mm). Pequeños nódulos pulmonares bilaterales de hasta 4 mm, sin cambios. Enfisema paraseptal y centrolobulillar leve. Grandes vasos del mediastino permeables y de calibre conservado. Catéteres yugulares bilaterales, con extremos en vena cava superior. Placas de ateroma hipodensas aórticas y en troncos supraaórticos. Corazón de tamaño normal. Calcificaciones coronarias. No se observa linfonodos mediastínicos mayores de 10 mm. Hidroneumotórax leve derecho. Esqueleto torácico sin lesiones infiltrativas. Sonda enteral avanzada a abdomen.

Impresión:
Opacidad nodular del lóbulo inferior izquierdo, su evolución sugiere una lesión inflamatoria. Mínimo hidroneumotórax derecho. Resto sin cambios significativos.